DESCRIPCIÓN DE HALLAZGOS: Árbol traqueobronquial principal permeable. No se observan focos de condensación. Nódulos pulmonares bilaterales, uno de 3 mm en el segmento apical del lóbulo superior derecho (imagen 67), otro de 2 mm en el segmento anterior del LSD (imagen 107), de 3 mm en el segmento apicoposterior del LSI (imagen 38) y de 3 mm del segmento basal lateral del LII (imagen 231), todos sin variaciones de tamaño respecto estudios previos. No han aparecido nuevos nódulos pulmonares. Sin derrame pleural ni engrosamientos pleurales. Grandes vasos mediastínicos de trayecto y calibre habitual. Corazón de tamaño normal, sin derrame pericárdico. No han aparecido adenopatías en el mediastino. Sin lesiones óseas de aspecto agresivo.
IMPRESIÓN: Pequeños nódulos pulmonares bilaterales, sin variación.